Tomografía computada de tórax

Descripción de hallazgos:
La masa mediastínica de baja densidad superior y anterior izquierda mide actualmente 10.7 x 10.7 x 10.2 cm (12 x 10 x 11 cm en estudio previo), produce desplazamiento del mediastino a derecha con leve compresión del VD, de la vena pulmonar superior y arteria pulmonar derecha, sin signos de invasión vascular. La vena braquiocefálica izquierda se observa de calibre conservado. No se observa signos de invasión de la pared costal. Nódulo con densidad partes blandas mediastínico anterior de 10 mm, por delante del tronco pulmonar, sin cambios. Árbol traqueo-bronquial permeable Atelectasia compresiva de segmento lingular y de segmentos basales del lóbulo inferior izquierdo, sin variaciones. Atelectasia parcial del lóbulo medio y lóbulo inferior derecho. No se observa nódulos pulmonares sospechosos. Derrame pleural laminar izquierdo. Derrame pericárdico leve, de similar cuantía. Corazón de tamaño normal. No se observa linfonodos mediastínicos aumentados de tamaño. Esqueleto torácico sin lesiones traumáticas ni infiltrativas evidentes. Reservorio de quimioterapia con extremo distal de catéter en vena cava superior.

Impresión:
Tumor mediastínico conocido que presenta discreto menor tamaño respecto a estudio previo. Derrame pericárdico leve y derrame pleural laminar izquierdo. Resto sin cambios.